HALLAZGOS: Se compara con examen del 2012. Aorta ascendente es de calibre normal, mide hasta 24 mm, sin engrosamiento parietal. Arco aórtico de calibre conservado, mide 20 mm, sin áreas de engrosamiento parietal. Troncos supraaórticos permeables, sin alteración parietal. Aorta descendente proximal con engrosamiento parietal, que se extiende hasta la unión toraco-abdominal, el que ha disminuido levemente en comparación con el control anterior, actualmente mide 3.5 mm. A nivel del tercio medio de la aorta descendente, se observa una dilatación de hasta 33 mm, sin cambios significativos con respecto al control previo. El tercio distal de la aorta torácica descendente se observa de calibre levemente disminuido, mide hasta un mínimo de 16 mm. Ramas intraabdominales sin alteraciones. No se identifican defectos de llene sugerentes de trombos en arteria pulmonar y sus ramas segmentarias y subsegmentarias. El tronco a nivel de la bifurcación mide 24 mm. Árbol traqueo-bronquial principal permeable. Pulmones adecuadamente insuflados, sin imágenes de condensación ni nódulos. Corazón de tamaño normal. No observo derrame pleural ni pericárdico. Linfonodos mediastínicos de tamaño conservado.
IMPRESIÓN DIAGNÓSTICA: Control de enfermedad de Takayasu, sin cambios significativos del calibre luminal, el grosor parietal ha disminuido levemente, no hay nuevos segmentos comprometidos.